Hallazgos:
Vía aérea principal permeable. Leve engrosamiento de las paredes bronquiales. Enfisema paraseptal substancial con bulas de hasta 25 mm y trazas de centroacinar. Tenue retículo subpleural basal anterior del LID y tenues opacidades en vidrio esmerilado en el aspecto posterior de ambos segmentos superiores de lóbulos inferiores. Nódulo sólido de 5 mm en el segmento basal lateral del LID (imagen 211). Superficies pleurales sin alteraciones. Corazón de tamaño normal. Calcificaciones coronarias. Pericardio fino. Grandes vasos mediastínicos de calibre normal. Placas cálcicas en la pared e la aorta y de troncos supraaórticos. No se observa adenopatías mediastínicas. Múltiples litiasis vesiculares. No se observa lesiones óseas de aspecto agresivo.

Impresión:
Enfisema pulmonar. Tenue retículo y opacidades en vidrio esmerilado en lóbulos inferiores. Pudiesen corresponder a signos iniciales de neumonía descamativa. Nódulo pulmonar derecho. Se sugiere controlar con TC en 12 meses. Ateromatosis aortocoronaria y supraaórtica. Colecistolitiasis.